TC de tórax
Hallazgos: Árbol traqueo bronquial principal permeable. Ambos vasos mediastínicos de calibre y trayecto normal. Pulmones insuflados, sin imágenes de condensación. Nódulo de 6 mm en el segmento superior del lóbulo inferior derecho. Múltiples adenopatías axilares y cervicales bajas, la mayor de ellas de 2.7 cm a nivel axilar izquierdo. Linfonodos paratraqueales superiores levemente aumentados de tamaño, sin embargo menores de 10 mm. Adenopatía retrocrural izquierda de 10 mm. No se observa derrame pleural ni neumotórax. Corazón de tamaño normal. No se observa derrame pericárdico.
Impresión diagnóstica: Adenopatías axilares y cervicales bajas bilaterales y retrocrural izquierda, que pueden estar en el contexto de un síndrome linfoproliferativo. Nódulo pulmonar en el segmento superior del lóbulo inferior derecho, de características indeterminadas.